Informe de TC de tórax

Descripción de hallazgos:
Tubo traqueal bien posicionado. Bronquios principales permeables. Parénquima pulmonar poco insuflados, atelectasia pasiva del lóbulo inferior derecho. Opacidad tenues mal delimitadas en vidrio esmerilado de predominio lóbulos superiores. Leve derrame pleural derecho, neumotórax laminar derecho. Sonda enteral por esófago torácico con extremo a nivel gástrico. Vía venosa subclavia izquierda con extremo en vena cava superior, vía venosa yugular derecha con extremo en aurícula derecha. Tubo pleural en el aspecto posterior - Superior de la cavidad derecha. Cambios postquirúrgicos en el aspecto posterior del hemitórax derecho.

Impresión:
Derrame pleural derecho asociado a atelectasia pasiva de lóbulo inferior derecho, mínimo neumotórax derecho. Tenues opacidades peribronquiales de aspecto inflamatorio - Infeccioso.